Informe de TC de tórax

Hallazgos:
Árbol traqueo-bronquial principal permeable, con algunas secreciones. Persiste leve compromiso pulmonar difuso, caracterizado por finas opacidades reticulares intralobulillares de distribución periférica con un leve gradiente ápico-basal, que se asocia a algunas bronquiolectasias en los ángulos costofrénicos, sin cambios significativos. No se observa panalización. Nódulos sólidos periféricos bilaterales de hasta 5 mm, sin cambos respecto de examen previo. Opacidad nodular en la cisura menor, aplanada que mide 6 mm, sin cambios. Pequeño nódulo en vidrio esmerilado en el lóbulo superior derecho, de 5 mm, sin cambios. Grandes vasos mediastínicos de trayecto y calibre normales. Corazón de tamaño normal. No se observa derrame pericárdico. No se observa linfonodos mediastínicos aumentado de tamaño. No se observa derrame pleural. Esqueleto torácico sin lesiones destructivas.

Impresión:
Enfermedad pulmonar difusa con fibrosis, con patrón de posible UIP, sin cambios con respecto de examen previo. Nódulos pulmonares de aspecto indeterminado, sin cambios.